Tomografía computada de tórax
Descripción de hallazgos: Árbol traqueo-bronquial principal permeable. Ascenso significativo del hemidiafragma derecho, con atelectasia parcial de lóbulo inferior ipsilateral y del lóbulo medio, de similar magnitud. Han progresado algunas opacidades de relleno alveolar periféricas en el segmento posterior del LSD, las que eran tenuemente visibles en examen previo. Persisten sin cambios significativos las imágenes de condensación y vidrio esmerilado peribronquiales basales posteriores de los lóbulos inferiores de predominio a derecha y de la língula, las basales asociadas a bronquiectasias por tracción. No se observa panalización. No ha variado significativamente el patrón en mosaico bilateral con áreas en vidrio esmerilado de predominio en lóbulos superiores. Persisten hipodensidad y disminución significativa del número de estructuras vasculares del lóbulo medio. Nódulo pulmonar sólido de 4 mm en el LSD (imagen 60), estable. Quiste pulmonar basal izquierdo de 59 mm, sin cambios. Superficies pericárdica sin alteraciones. No se observa derrame pleural. Corazón de tamaño normal. Calcificaciones coronarias. Leve dilatación de la aorta descendente proximal de hasta 38 mm. Resto de los grandes vasos mediastínicos de calibre normal, algo elongados. Algunas placas calcificadas marginales en el arco aórtico y aorta descendente. No se observa linfonodos mediastínicos aumentados de tamaño. Esqueleto torácico sin lesiones destructivas ni infiltrativas evidentes. Pequeña hernia hiatal por deslizamiento. Segmentectomía hepática derecha. Imágenes quísticas y calcificaciones en la cola del páncreas. Masa renal derecha sólida del polo superior de 42 mm y quistes renales bilaterales, conocidos. Algunos divertículos de colon, sin signos de complicación.
Impresión: Estabilidad de las imágenes de condensación peribroncovasculares de los lóbulos inferiores y aparición nuevos focos periféricos en el LSD. Considerar en el diagnóstico diferencial neumonía en organización. Signos de parálisis diafragmática derecha. Pequeño nódulo pulmonar del LSD, estable. Leve dilatación de la aorta descendente. Ateromatosis aórtica y coronaria. Hernia hiatal.